Informe de TC de tórax

Hallazgos:
Árbol traqueo-bronquial principal permeable. No se observa imágenes de condensación ni nódulos de aspecto sospechoso. No se observa derrame pleural ni pericárdico. Corazón de tamaño normal. Grandes vasos mediastínicos permeables y de trayecto conservados. Placas de ateroma parcialmente calcificadas aórticas. No se observa circulación colateral torácica. No se observa linfonodos mediastínicos, axilares ni supraclaviculares aumentados de tamaño. Esqueleto torácico sin lesiones traumáticas ni infiltrativas. Pequeño foco esclerótico en el cuerpo vertebral de T2, posiblemente foco de enostosis.

Impresión diagnóstica:
Ateromatosis aórtica.